Informe de TC de tórax

Descripción de hallazgos:
Árbol traqueo-bronquial principal permeable. Bronquiectasia aislada en el segmento apicoposterior de lóbulo superior izquierdo. Pulmones sin imágenes de condensación. Bandas atelectásicas bibasales. No se observa nódulos mayores de 5 mm. Mínimo enfisema centrolobulillar. Superficies pleurales y pericardio sin alteraciones. Corazón de tamaño normal. Grandes vasos mediastínicos de trayecto y calibre normal. Extensa ateromatosis cálcica aortica, coronaria y de vasos supraaórticos. Linfonodo paracardíaco derecho de 6 mm. No se observa otros linfonodos mediastínicos mayores de 10 mm. Espondilosis dorsal junto a nódulos de Schmörl multisegmentaria. No se observa lesiones traumáticas ni infiltrativas.

Impresión:
Pequeña adenopatía paracardíaca derecha, inespecífica. Extensa ateromatosis aorto-coronaria y de los vasos supraaórticos.